Hallazgos:
Tráquea y grandes bronquios permeables, no observo bronquiectasias. Moderada cantidad secreciones adosadas a la pared la tráquea y los bronquios principales. Tapón mucoso ocupando bronquios segmentarios del lóbulo inferior derecho. Enfisema pulmonar de carácter leve, distribución homogénea. Leve engrosamiento de los septos interlobulillares, más evidentes en lóbulos superiores. Pequeñas opacidades de relleno alveolar de predominio basal que no presenta cambios significativos. Quiste de contenido aéreo de paredes finas en el lóbulo inferior del pulmón izquierdo, que presenta cambios significativos. Derrame pleural de leve cuantía bilateral, sin evidencia de encapsulamiento. Linfonodos mediastínicos paratraqueales inferiores y supraaórticos hasta 10 mm no confluentes. No observo derrame pericárdico. Calcificación ateromatosa del arco aórtico y los troncos supraaórticos y arterias coronarias. Corazón de tamaño normal. Resto sin cambios.

Impresión diagnóstica:
Impactación mucosa bronquial de predominio basal mayor que en el estudio previo. Ha aparecido derrame pleural bilateral. Condensación atelectásica basal de lóbulos inferiores sin cambios significativos. Quiste de contenido aéreo en lóbulo inferior izquierdo, que no ha variado. Enfisema pulmonar leve. Acentuada ateromatosis cálcica aortocoronaria. Resto sin cambios.